Descripción de hallazgos:
Tráquea y bronquios principales permeables. No se observan focos de condensación. Nódulos sólidos de 4 mm ubicado en el segmento anterior del lóbulo superior izquierdo (imagen 30) y de 6 mm en língula (imagen 79), no visualizados en estudio previo. Pleuras y pericardio sin alteraciones. Corazón de tamaño normal. Grandes vasos mediastínicos de trayecto y calibre conservado. Linfonodos hiliares y mediastínicos de tamaño normal, sin cambios respecto a estudio previo. Esqueleto torácico sin lesiones infiltrativas ni traumáticas evidentes. Catéter venoso central con reservorio, con extremo distal en vena cava superior. Pequeños nódulos hipodensos tiroideos derechos.

Impresión:
Nódulos pulmonares en lóbulo superior izquierdo, no presentes en estudio previo.